Informe de TC de tórax

Descripción de hallazgos:
Se obtuvo representación adecuada del territorio arterial pulmonar con la inyección de contraste endovenoso. El tronco de la arteria pulmonar es de calibre normal (2,6 cm). Hay un defecto de llene ocupando rama subsegmentaria basal posterior del lóbulo inferior derecho. No observo defectos de llene centrales. Aorta torácica de calibre normal con marcada ateromatosis del arco y segmento descendente. Severa calcificación de la válvula aórtica con dilatación de la aorta ascendente de hasta 4,6 cm. Corazón de tamaño normal. Foco periférico de consolidación en el lóbulo inferior izquierdo. Moderado enfisema pulmonar. Tiroides difusamente aumentada de tamaño.

Impresión:
No hay evidencia de tromboembolismo pulmonar central, solo un pequeño trombo de nivel subsegmentario en el lóbulo inferior derecho. Signos de estenosis de la válvula aórtica con dilatación de la aorta ascendente. Bocio.